Informe de TC de tórax
Hallazgos: Vía aérea principal permeable. Leve engrosamiento difuso de las paredes bronquiales. No se observa focos de condensación ni nódulos. Superficies pleurales y pericardio sin alteraciones. Corazón de tamaño normal. Grandes vasos mediastínicos permeables y de calibre conservado. Ateromatosis aórtica. Reservorio de quimioterapia en región pectoral superior derecha, con extremo de catéter en vena cava superior. No se observaron linfonodos hiliares ni mediastínicos aumentados de tamaño. Cambios quirúrgicos de esófago - entero anastomosis, no se observa masas adyacentes. No se observan lesiones óseas de aspecto agresivo.
Impresión diagnóstica: Sin evidencias de diseminación torácica. Ateromatosis aórtica.